Tomografía computada de tórax

Hallazgos:
Se logra adecuado contraste a nivel de arteria pulmonar y ramas segmentarias. No se observan defectos de llene sugerentes de trombos. Arteria pulmonar a nivel de la bifurcación de calibre normal. Cámaras cardiacas de tamaño normal, sin desviación de septo y con relación VD/VI menor a 1. Árbol tráqueo-bronquial principal permeable. Grandes vasos mediastínicos de trayecto y calibre normal. Focos de condensación del lóbulo inferior derecho asociado a opacidades en banda de aspecto atelectásico y engrosamiento pleural ipsilateral con discretas densidades reticulares y grasa extrapleural sin alteraciones. No se observa linfonodos mediastínicos aumentados de tamaño.

Impresión:
Examen sin evidencia de tromboembolismo pulmonar. Focos de condensación en el lóbulo inferior derecho asociado a discreto engrosamiento pleural de aspecto benigno, puede tener un origen inflamatorio infeccioso, se sugiere controlar.